Informe de TC de tórax
Descripción de hallazgos: Vía aérea central permeable. No se observan focos de condensación ni nódulos sospechosos. Trazas de enfisema centroacinar. Nódulos pulmonares en lóbulo superior derecho sin cambios (imágenes 28 y 67). No han aparecido nuevos nódulos. Superficies pleurales sin alteraciones. Corazón de tamaño normal. Calcificaciones coronarias. Pericardio fino. Pequeñas calcificaciones en el plano valvular aórtico. Grandes vasos mediastínicos de calibre normal. Origen común de carótida izquierda tronco braquiocefálico derecho como variante. Placas de ateroma calcificadas en aorta descendente y troncos supraaórticos. No se observan adenopatías mediastínicas. Tiroides de tamaño normal con nódulo hipodenso de 4 mm a derecha. No se observa lesiones óseas de aspecto agresivo.
Impresión diagnóstica: Pequeños nódulos pulmonares derecho estables. Leve enfisema pulmonar estable. Ateromatosis aortocoronaria y supraaórtica. Pequeño nódulo tiroideo derecho.